TOMOGRAFÍA COMPUTADA DE TÓRAX
DESCRIPCIÓN DE HALLAZGOS: Árbol tráqueo-bronquial principal permeable. Grandes vasos mediastínicos de trayecto y calibre normal. Pulmones bien insuflados, sin imágenes de condensación ni nódulos. La imagen nodular vista en la radiografía, corresponde a una fusión parcial de los arcos anteriores del 3er y 4to arco costal, que impronta el parénquima pulmonar, sin significado patológico. Opacidad lineal de aspecto atelectásico en base derecha. No se observa derrame pleural. No se observan linfonodos mediastínicos aumentados de tamaño. Corazón de tamaño normal. Ateromatosis cálcica de aorta y coronarias.
IMPRESIÓN: Variante anatómica de la parrilla costal. No hay evidencias de nódulo pulmonar.